Informe de TC de tórax

Hallazgos:
Vía aérea principal permeable. Las opacidades residuales en vidrio esmerilado de los lóbulos superiores persisten sin cambios de 4 mm derecha y de 3 mm a izquierda (Serie 2 Imágenes 52 y 43, respectivamente). No se observan focos de condensación. No se observa derrame pleural. Corazón de tamaño normal. Leve derrame pericárdico. Grandes vasos mediastínicos de calibre y trayecto normal. No se observan linfonodos aumentados de tamaño. Esqueleto torácico sin lesiones de una de las estructuras. Cambios degenerativos de la columna dorsal.

Impresión diagnóstica:
Estudio sin evidencia de diseminación torácica del primario conocido. Persisten opacidades en vidrio esmerilado de los lóbulos superiores sin cambios respecto a estudio previo.